TC DE TÓRAX
DESCRIPCIÓN DE HALLAZGOS: Examen técnicamente adecuado, con buena opacificación de la arteria pulmonar y sus ramas segmentarias, sin identificar defectos de llene en el árbol arterial pulmonar compatibles con trombos. Tronco de la arteria pulmonar de 32 mm de diámetro. Cámaras cardiacas de tamaño conservado, con relación VD/VI menor a 1. Leve derrame pericardico. El resto de los grandes vasos mediastinicos de calibre normal. Placas de ateroma calcificadas en vasos supraaórticos, arco y aorta torácica. Adenopatía paratraqueal inferior derecha de 10 mm. Moderado derrame pleural bilateral, con contenido denso, de leve mayor cuantía que en examen previo, sin evidencias de sangrado activo. Árbol traqueo-bronquial principal permeable. Focos de condensación en el lóbulo superior e inferior izquierdos, con mayor compromiso condensante del segmento ápico posterior y segmentos basales de lóbulo inferior izquierdo asociado a opacidad en vidrio esmerilado, con tenue compromiso del segmento posterior de lóbulo superior derecho. Engrosamiento septal liso bilateral, de mayor cuantía a izquierda, de leve menor magnitud que en examen previo. Disminución de altura de cuerpos vertebrales T9 y T10 asociado a erosión en plataformas vertebrales, sin colecciones evidentes, sin cambios. Resto del estudio no ofrece nuevos hallazgos de relevancia que consignar.
IMPRESIÓN DIAGNÓSTICA: Examen sin evidencias de tromboembolismo pulmonar. Focos de condensación y opacidades en vidrio esmerilado en el lóbulo superior e inferior izquierdos, que pueden estar en contexto de cuadro inflamatorio-infeccioso o de congestión pulmonar. Engrosamiento septal liso bilateral mayor a izquierda, sugerente de congestión pulmonar. Moderado derrame pleural bilateral, con contenido denso, considerar dentro de los diagnósticos diferenciales hemotórax. Leve derrame pericárdico. Dilatación del tronco de la arteria pulmonar, que puede estar en contexto de hipertensión pulmonar. Adenopatía mediastínica, de aspecto reactivo. Ateromatosis de vasos supraaórticos y aorta.